DESCRIPCIÓN DE HALLAZGOS:
Arbol traqueo-bronquial principal permeable, se identifica pequeña imagen nodular endoluminal adosada al aspecto lateral derecho de la tráquea que no se moviliza con la tos, de naturaleza indeterminada. No se identifican imágenes de condensación. Ascenso del hemidiafragma derecho. Atelectasia pasiva de segmentos basales del lóbulo inferior derecho y atelectasia parcial de segmento superior del lóbulo inferior derecho y lóbulo medio. Imagen nodular a nivel de la porción central del segmento ápico-posterior del lóbulo superior izquierdo, de 8 mm adyacente a la cual se observa imagen quística de 10 mm (IMG 58). Pequeño nódulo a nivel del segmento posterior del lóbulo superior derecho, de 3 mm (IMG 41). Se identifican otras tres imágenes nodulares de 4 mm de diámetro a nivel del segmento ápico-posterior para el lóbulo superior izquierdo, segmento superior de la língula y segmento basal lateral del lóbulo inferior derecho (IMG 35, 80 y 102 respectivamente). No se observa derrame pleural. Pericardio sin alteraciones. Corazón de tamaño normal. El tronco de la arteria pulmonar mide hasta 30 mm. El resto de los grandes vasos mediastínicos es de calibre y trayecto normales. Calcificaciones parietales aórticas. Marcapaso en tejido celular subcutáneo a nivel de la región infraclavicular izquierda con electrodos cuyos extremos distales se ubican en aurícula y ventrículo derechos. No se observa linfonodos mediastínicos aumentados de tamaño. Se identifican algunos linfonodos mediastínicos e intrapulmonares izquierdos calcificados. Hernia hiatal. Disminución de calibre del tronco braquiocefálico izquierdo que sugiere secuelas de trombosis venosa. Esqueleto óseo torácico sin lesiones traumáticas ni destructivas evidentes.

IMPRESIÓN:
Atelectasia de segmentos basales del lóbulo inferior derecho y parcial del lóbulo medio, con ascenso diafragmático ipsilateral. Pequeños nódulos pulmonares de naturaleza indeterminada. Ateromatosis aórtica.